HALLAZGOS:
Vía aérea principal permeable. Pulmones regularmente insuflados, sin imágenes de condensación ni nódulos sospechosos. Pequeñas opacidades de aspecto hipoventilatorio basales. No se identifica derrame pleural ni neumotórax. Corazón de tamaño normal. No se identifica derrame pericárdico. Grandes vasos mediastínicos de trayecto y calibre normales. No se observan adenopatías mediastínicas. Escaso remanente tímico. No se identifica lesiones óseas agresivas en esqueleto torácico. Vía venosa central de inserción periférica con extremo distal en vena cava superior. Cambios postquirúrgicos de gastrectomía y by-pass.

IMPRESIÓN:
Sin signos de neumonía.